TOMOGRAFÍA COMPUTADA DE TÓRAX

HALLAZGOS:
Fractura séptimo arco costal derecho, neumotórax derecho hace 20 años. Vía aérea principal permeable. No se observa focos de condensación ni nódulos sospechosos. No se identifica neumotórax ni derrame pleural. Grandes vasos mediastínicos de calibre normal. Corazón de tamaño normal, no se observa derrame pericárdico. Pequeña hernia hiatal por deslizamiento. Linfonodos normales. Fractura de rasgo transverso del séptimo arco costal lateral derecho, no desplazada, con leve aumento de volumen de las partes blandas adyacentes.

IMPRESIÓN DIAGNÓSTICA:
Fractura costal derecha no desplazada. Hernia hiatal.